TC de tórax
Descripción de hallazgos: Tráquea y bronquios principales permeables, de calibre normal. No se identifican imágenes de condensación. No se observa nódulos pulmonares de aspecto sospechoso. Superficies pleurales y pericardio sin alteraciones. Grandes vasos mediastínicos de calibre y trayecto normal. No se identifican adenopatías mediastínicas ni hiliares. Linfonodos axilares de morfología conservada. Tejido tímico en mediastino anterior de características habituales. Esqueleto torácico sin lesiones de aspecto agresivo ni destructivo evidentes.
Impresión: Examen sin hallazgos patológicos.